TOMOGRAFÍA COMPUTADA DE TÓRAX

HALLAZGOS:
Cambios postquirúrgicos por lobectomía previa. Arbol traqueobronquial permeable, de trayecto normal. Grandes vasos de trayecto y diámetro normales. Aorta ascendente mide 29 mm, la descendente mide 23 mm. El tronco de la arteria pulmonar mide 22 mm. Corazón de tamaño normal. Pericardio sin alteraciones. Bandas retráctiles apicales derechas compatibles con fibrosis sin cambios. Leve derrame en el aspecto posterior basal del pulmón izquierdo, menor que en estudio previo. Dos nódulos subpleurales previamente descritos sin cambios. Dos nódulos pulmonares en vidrio esmerilado, de 2 y 4 mm en la periferia de los segmentos basales del LID. No se observa adenopatías mediastínicas ni hiliares.

IMPRESIÓN:
Posible derrame pleural loculado a izquierda. Dos nódulos subpleurales sin cambios con respecto a examen previo. Dos nódulos pulmonares subsólidos, sin cambios respecto a exámenes previos.